Informe de TC de tórax

Hallazgos:
Vía aérea principal permeable. Disminución de volumen lóbulo medio, con algunas bandas parenquimatosas y leve engrosamiento septal, asociado a pequeñas áreas de relleno alveolar periféricas. Leve derrame pleural derecho. Grandes vasos mediastínicos de calibre y trayecto conservados. Corazón de tamaño normal. Pericardio sin alteraciones. Linfonodos axilares y mediastínicos bilaterales sin cambios. Linfonodos retrocrurales de hasta 5 mm. Cambios post quirúrgicos en la pared torácica lateral derecha, con resección de parte de la 6ta a la 10ma costillas y placa estabilizadora anclada en 8vo arco costal posterior y nivel del 6to cartílago costal derechos. Líquido laminar en el plano muscular y signos de edema del plano adiposo subcutáneo por sobre la placa. Líquido laminar perihepático.

Impresión:
Cambios de aspecto postquirúrgicos en pared torácica derecha, según lo descrito. Leve derrame pleura derecho. Atelectasia parcial y leve edema del lóbulo medio, posiblemente posquirúrgico.